Tomografía computada de tórax

Descripción de hallazgos:
Traquea y bronquios permeables, de calibre normal. No se observan focos de condensación ni nódulos sospechosos. Opacidades en vidrio esmerilado bilateral peribronquiales a derecha y más difusas en el lado izquierdo comprometiendo los lóbulos superiores. Algunas opacidades nodulares inflamatorias. Banda atelectásica basal derecha. Leve derrame pleural derecho. Aorta torácica y arteria pulmonar de calibre conservado. Vía venosa en vena cava superior. Corazón de tamaño normal. Linfonodos hiliares y mediastínicos de tamaño normal. Hernia hiatal por deslizamiento. No se identifican lesiones óseas.

Impresión:
Opacidades en vidrio esmerilado superiores bilaterales de aspecto inflamatorio inespecíficas. El diagnóstico diferencial incluye la posibilidad de neumonia covid19. Leve derrame pleural derecho.